Tomografía computada de tórax

Hallazgos:
Árbol traqueo bronquial principal permeable. No se observa focos de condensación. Nódulo de 4 mm del segmento posterior del lóbulo superior derecho (imagen 96), sin cambios. Nódulo de 3 mm del segmento lateral del lóbulo medio (imagen 157), sin cambios. Nódulo del segmento superior de la língula (imagen 171), sin cambios. No han aparecido nuevos nódulos. Superficies pleurales y pericardio sin alteraciones. Corazón de tamaño normal. Grandes vasos mediastínicos de calibre y trayecto normales. No se observa linfonodos mediastínicos aumentados de tamaño. Esqueleto torácico sin lesiones traumáticas ni infiltrativas evidentes.

Impresión diagnóstica:
Control de nódulos pulmonares, sin variaciones con respecto al estudio previo.